Informe de TC de tórax

Antecedentes:
Cáncer de recto en seguimiento. Se compara con examen de febrero de 2017.

Hallazgos:
Vía aérea principal permeable. Bronquiectasias cilíndricas en el segmento lateral del lóbulo medio, con algunas secreciones en el lumen. Opacidades en banda retráctiles en el lóbulo superior izquierdo, de aspecto secuelar. No se observa focos de condensación ni nódulos pulmonares mayores de 4 mm. No se observa derrame pleural. Grandes vasos mediastínicos permeables y de calibre conservado. Corazón de tamaño normal. Calcificaciones en arterias coronarias. Leve cantidad de líquido pericárdico. Linfonodo paracardíaco derecho de 7 mm, de leve mayor tamaño, inespecífico. No se observa otros linfonodos mediastínicos aumentados de tamaño. Esqueleto torácico sin lesiones destructivas. Pequeña hernia diafragmática posterior derecha con contenido adiposo.

Impresión:
Bronquiectasias del lóbulo medio.